TC de tórax
Hallazgos: Árbol traqueo-bronquial principal permeable. No se observan imágenes de condensación. Nódulo calcificado de 3 mm en segmento basal lateral del lóbulo inferior derecho (imagen 223). No se observan nódulos sospechosos. Superficies pleurales y pericardio sin alteraciones. Corazón de tamaño normal. Grandes vasos mediastínicos de trayecto y calibre normales. Finas calcificaciones en el arco aórtico y aorta descendente. No se observan linfonodos hiliares o mediastínicos aumentados de tamaño. Esqueleto torácico sin lesiones traumáticas ni infiltrativas evidentes. Pequeño nódulo tiroideo derecho.
Impresión: Examen sin signos de diseminación torácica. Ateromatosis aórtica.